TC de tórax
Hallazgos: Vía aérea principal permeable, secreciones en el lumen de la tráquea. No se observa focos de condensación ni nódulos pulmonares de morfología sospechosa. Tampoco se identifica derrame pleural. Grandes vasos mediastínicos de calibre conservado. No se observan calcificaciones de la aorta ascendente tubular. Corazón de tamaño conservado. Stents en territorio coronario izquierdo y calcificaciones coronarias. No se observa derrame pericárdico. Tampoco se observaron adenopatías. La distancia mínima entre la tabla interna del esternón y el pericardio es de 7 mm, medido a nivel de la articulación xifoidea. Sin lesiones óseas de carácter destructivo.
Impresión: Ateromatosis coronaria.